Informe de TC de tórax

Hallazgos:
Tráquea y bronquios de calibre normal, permeables. Persisten pequeños tapones mucosos bronquiolares distales bilaterales, sin cambios No se observan áreas de condensación ni lesiones nodulares pulmonares. Fina densidad lineal de aspecto residual en el segmento lateral del lóbulo medio. Persiste engrosamiento de casquetes pleurales apicales bilaterales, simétricos. No se observa derrame pleural. Corazón de tamaño normal. Arteria pulmonar de calibre conservado. Aorta de calibre normal. Ateromatosis aortica, sin cambios. No se han agregado adenopatías en mediastino. Nódulo calcificado mamario izquierdo de 7 mm, sin cambios. No se han agregado lesiones óseas. Cambio degenerativos de la columna dorsal.

Impresión:
Escasas imágenes de impactación mucosa bronquial. Ateromatosis aortica leve. Escasas imagenes de aspecto residual en ápices pulmonares, sin cambios.